TC DE TÓRAX
DESCRIPCIÓN DE HALLAZGOS: Tráquea y bronquios fuentes permeables. No se observa condensación, derrame pleural ni neumotórax. No se observa linfonodos mediastínicos mayores de 10 mm. Corazón de tamaño normal, el pericardio se ubica a 9 mm de la tabla interna del esternón. Sin derrame pericárdico. Extensa ateromatosis calcificada de vasos coronarios, también hay calcificaciones en aorta y origen de la arteria subclavia izquierda. No se observa placas calcificadas en la aorta ascendente tubular. Tronco de la arteria pulmonar de calibre normal, mide 26 mm. Esqueleto torácico sin lesiones destructivas.
IMPRESIÓN: Ateromatosis aortocoronaria.